Informe de TC de tórax
Hallazgos: Aorta torácica permeable, sin imágenes parietales espontáneamente hiperdensas ni flap de disección. Destaca engrosamiento parietal concéntrico aórtico difuso, que compromete desde la raíz aórtica hasta la aorta abdominal, extendiéndose hacia los tronco supraaórticos, donde disminuye el calibre de éstos, especialmente el calibre de la arteria carótida común izquierda. Calcificaciones parietales en aorta descendente. Impresiona no existir compromiso del origen de las arterias coronarias. Arteria pulmonar permeable y de calibre normal a nivel del tronco. Aumento de grosor parietal y disminución de calibre de la arteria lobar inferior derecha con extensión a ramas segmentarias basales. Dilatación de arterias bronquiales. Aumento de volumen y densidad del tejido adiposo mediastínico. Corazón de tamaño conservado. No se observa derrame pericardico. Adenopatías mediastínicas prevasculares, parartaqueales y subcarinales, algunas dispuestas en conglomerados. Vía aérea principal permeable. Focos de condensación periféricos y de distribución peribroncovascular, algunos nodulares en lóbulo medio y lóbulo inferior derecho. Nódulos subpleurales derechos menores de 4 mm asociados a leve engrosamiento septal en el lóbulo inferior. Pequeños nódulos pulmonares izquierdos menores de 4 mm.
Impresión: Hallazgos compatibles con arteritis de grandes vasos, con compromiso de aorta, troncos supraaórticos y ramas de arteria pulmonar derecha, con estenosis crítica de carótida común izquierda. Focos de condensación nodulares derechos, posiblemente manifestación de vasculitis. Sin embargo, no es posible descartar naturaleza infecciosa. . Pequeños nódulos pulmonares bilaterales, algunos de distribución perilinfática. Adenopatías mediastínicas.